TC de tórax
Descripción de hallazgos: Árbol tráqueo-bronquial principal permeable. Grandes vasos mediastínicos de trayecto y calibre normal. Pulmones bien insuflados, sin imágenes de condensación. Pequeñas opacidades alargadas de base pleural, en ambos campos, no de aspecto nodular. No se observa derrame pleural. Linfonodo mediastínico de 10mm paratraqueal alto derecho, con hilio adiposo conservado. Corazón de tamaño normal.
Impresión: Linfonodo de tamaño limite paratraqueal, inespecifico.